Tomografía computada de tórax

Hallazgos:
Material denso, compatible con trombos en el lumen de ambas ramas pulmonares principales. El tronco de la arteria pulmonar aumentado de calibre, mide 34 mm, rama interlobar derecha dilatada, rama interlobar izquierda levemente disminuida, de calibre. Traquea y bronquios principales permeables. Pulmones regularmente insuflados, opacidad en banda de aspecto atelectásico en el segmento lingular inferior. No observo focos de consolidación. Fenómenos hipoventilatorios en la base pulmonar derecha. Múltiples fracturas costales consolidadas bilaterales. Extensa calcificación de aorta y troncos supraaórticos.